Informe de TC de tórax
Descripción de hallazgos: Examen limitado por importantes artefactos de movimiento. Árbol tráqueo-bronquial principal permeable, de calibre normal. Pulmones adecuadamente insuflados. Se compara con tomografía computada previa de enero 2009, apreciándose desaparición del patrón micronodular difuso. Persiste solo un grupo de densidades micronodulares perifericas, de aspecto inespecifico en ambos lobulos superiores. Fina banda atelectásica en la língula y en lobulo inferior derecho. Grandes vasos mediastínicos de calibre normal, permeables, se observan algunas placas de ateroma calcificadas en el arco aórtico, sin estenosis significativa. No se derrame pleural ni signos de neumotórax. No se identifica linfonodos mediastínicos aumentados de tamaño.